TC de tórax

Antecedentes clínicos:
Shock séptico de foco indeterminada.

Hallazgos:
Vía aérea permeable. Corazón de configuración normal. No se observa derrame pericárdico. No hay adenopatías hiliares ni mediastínicas. Dilatación del esófago torácico con contenido hidroaéreo. Atelectasias subsegmentarias lineales bilaterales. Focos de condensación con componente atelectásico bibasales. No se observa derrame pleural ni neumotórax. Compromiso degenerativo de la columna dorsolumbar.

Impresión:
Condensación atelectásica de ambas bases pulmonares. Dilatación del esófago torácico contenido hidroaéreo.